Informe de TC de tórax
Hallazgos: Adecuada opacificación de la arteria pulmonar y sus ramas principales, identificando un pequeño defecto de llene central en la rama segmentaria basal medial del lóbulo inferior derecho. No identifico otros trombos categóricos en el árbol arterial pulmonar. Corazón de tamaño normal, con adecuada relación de las cámaras ventriculares. Tronco de la arteria pulmonar de calibre normal, mide 27 mm. Adenopatías paratraqueales inferiores e hiliares derechas y subcarinales de hasta 14 mm. Respecto a la tomografía del día previo, se observa similar extensión y densidad de los focos de condensación de predominio peribroncovascular y de las opacidades en vidrio esmerilado que se asocian a discreta retracción bronquial y disminución de volumen. Derrame pleural ni pericárdico. Resto del estudio sin cambios.
Impresión diagnóstica: Tromboembolismo pulmonar agudo de una rama segmentaria basal derecha, sin signos de sobrecarga del VD. Control de neumonía covid 19 conocida, con estabilidad de las opacidades pulmonares bilaterales, que muestran patrón “ tipo neumonía organizada". Adenopatías hiliares y mediastínicas, de aspecto reactivo.